TC de tórax
Hallazgos: Árbol traqueobronquial principal permeable. No se identifican focos de condensación. Retículo subpleural y opacidades en vidrio esmerilado de predominio basal y periférico en ambos campos pulmonares, asociado a algunas bronquiolectasias. No se identifica panalización. Numerosos pequeños nódulos pulmonares bilaterales, la mayoría sólidos y otros sub sólidos, de predominio en lóbulos superiores, que miden entre 2 y 5 mm, con el de mayor tamaño en segmento apical del lóbulo superior derecho (imagen 42). Escasos quistes aéreos aislados de hasta 8 mm. Corazón de tamaño normal. Pericardio fino, sin derrame. No se observa derrame pleural. Grandes vasos mediastínicos permeables, de calibre y trayecto conservados. Linfonodos mediastínicos de tamaño normal. Esqueleto torácico sin lesiones agresivas evidentes.
Impresión: Signos de enfermedad pulmonar intersticial difusa con patrón indeterminado para neumonía intersticial usual. Pequeños nódulos pulmonares bilaterales, indeterminados.